Informe de TC de tórax
Descripción de hallazgos: Examen técnicamente adecuado, con buena opacificación de la arteria pulmonar y sus ramas. No se observan defectos de llene en el árbol arterial pulmonar compatibles con trombos. Tronco de la arteria pulmonar de 33 mm de diámetro. Leve dilatación de cavidades cardiacas derechas, con desviación del septum interventricular hacia la izquierda y con relación VD/VI > 1. Grandes vasos mediastínicos sin alteraciones. Catéter venoso de hemodiálisis ingresando por vía subclavia derecha, con su extremo insinuado a vena cava inferior. Adenopatías paratraqueales, subcarinales y paraórticas de hasta 17 mm Leve dilatación del esófago distal, similar a examen previo. Superficies pleurales y pericardio sin alteraciones. Árbol traqueo-bronquial principal permeable. Dilatación bronquial cilíndrica y varicosa, mayor en los lóbulos inferiores, similar a examen previo. Imágenes reticulares y bronquiolectasias por tracción en ambas bases pulmonares. Enfisema paraseptal. En el presente control han aparecido extensas áreas de densidad en vidrio esmerilado, bilaterales, de predominio peribroncovascular y en los lóbulos inferiores. Esqueleto torácico sin alteraciones significativas.
Impresión: Examen sin evidencias de tromboembolismo pulmonar. Signos de hipertensión pulmonar, con sobrecarga ventricular derecha Signos de enfermedad pulmonar difusa. Densidades en vidrio esmerilado bilaterales, de reciente aparición, inespecíficas. Pueden corresponder a patología infecciosa.